TOMOGRAFÍA COMPUTADA DE TÓRAX

DESCRIPCIÓN DE HALLAZGOS:
La imagen de masa que era evidente en el lóbulo inferior derecho actualmente corresponde a un grupo de bronquiectasias quísticas con escaso contenido intraluminal y algunas calcificaciones. No se observa masa pulmonar. Finas densidades reticulares y bronquiectasias por tracción de ubicación cortical y en ambos lóbulos inferiores sugerentes de algún grado de fibrosis pulmonar. Aorta torácica con extensas calcificaciones parietales, no hay adenopatías mediastínicas. Esófago torácico moderadamente dilatado. La lesión sólida suprarrenal izquierda no ha variado de tamaño, mide 2,7 cm. No observo derrame pleural. Corazón de tamaño normal. No hay alteraciones pericárdicas.

IMPRESIÓN:
Dado los cambios evolutivos, la imagen de masa evidente en el estudio previo corresponde a bronquiectasias que en dicho examen presentaban contenido y posiblemente un foco neumónico en el parénquima adyacente, actualmente presentan escaso contenido, no hay evidencia de masa pulmonar. Ateromatosis cálcica aórtica y coronaria. Nódulo suprarrenal izquierdo, sin variaciones respecto a estudio previo, pudiera corresponder a un adenoma con bajo contenido adiposo.